Informe de TC de tórax
Hallazgos: Cambios postquirúrgicos de procedimiento de Nuss, con barra metálica retroesternal. Disminución del diámetro anteroposterior del tórax (índice de Haller = 2,9 en inspiración), con impronta leve del VD, sin desplazamiento significativo de las estructuras mediastínicas. No se observan signos de complicación, en particular no se identifica neumotórax, derrame pleural o pericárdico ni colecciones esternales. Árbol traqueo-bronquial principal permeable. Pulmones sin imágenes de condensación ni nódulos. Grandes vasos mediastínicos de trayecto y calibre normales. No se observan adenopatías mediastínicas No se identifica otras alteraciones del esqueleto torácico.
Impresión: Control de pectus excavatum .